Tomografía computada de tórax
Hallazgos: Reemplazo de aorta ascendente y válvula aórtica. A nivel de la anastomosis distal se observa saliente de perfil sacular del medio de contraste, dependiente del lumen falso contenido dentro de una colección periprotésica de 9,6 cm de diámetro que se extiende desde el tracto de salida de la aorta hasta el inicio del arco aórtico. Dicha colección comprime la rama derecha de la arteria pulmonar, la que alcanza un diámetro de 1 cm aproximadamente. El contenido de esta colección es hiperdenso (hasta 70 UH), lo que sugiere contenido hematico. El flap de disección se extiende hasta la porción visible de la aorta abdominal y presenta varios puntos de reentrada, tanto a nivel de las ramas del arco aortico como en el arco aortico y aorta descendente. El tronco celiaco y arteria mesenterica superior emergen desde el lumen verdadero. A nivel del arco, el flap de disección se extiende hacia las ramas supraaórticas en un corto trecho Arbol traqueobronquial de calibre normal, permeable. Campos pulmonares adecuadamente expandidos sin imágenes de condensaciones ni nódulos. No se observa derrame pleural ni signos de neumotórax. Alambres de cerclaje esternal y clips quirúrgicos en el mediastino anterior.
Impresión diagnóstica: Pseudoaneurisma por rotura del falso lumen a nivel de la anastomosis distal, contenido por gran hematoma periprotésico Signos de compresión extrínseca de la arteria pulmonar a nivel del tronco y su rama derecha.